Tomografía computada de tórax

Descripción de hallazgos:
Pequeño nódulo del lóbulo superior izquierdo de 3 mm de diámetro sin variaciones. No han aparecido nuevos nódulos pulmonares. La imagen de adenopatías residuales del mediastino anterior no ha variado su tamaño. Las estructuras vasculares mediastínicas no presentan alteraciones. Árbol tráqueo bronquial principal permeable. No se observa derrame pleural. Cámaras cardiacas de tamaño normal. Algunas placas ateromatosas en las paredes aórticas.